Descripción de hallazgos: Sospecha de tromboembolismo pulmonar, TVP extensa. Hallazgos. Adecuado contraste de la arteria pulmonar y sus ramas, defecto de llenado lineal en la rama para el lóbulo inferior derecho de la arteria pulmonar, compatible con trombo. Tronco de la arteria pulmonar de calibre normal. Corazón con leve dilatación de las cavidades derechas. Extensas calcificaciones en arterias coronarias, en el anillo mitral y plano valvular aórtico. No se observa derrame pericárdico. Aorta torácica permeable de calibre normal, con placas de ateroma calcificadas parietales. Pequeña hernia hiatal por deslizamiento. No se observa derrame pleural ni adenopatías según criterio de tamaño. Vía aérea principal permeable. Bandas atelectásicas bibasales. Pequeño nódulo calcificado benigno en el lóbulo superior derecho. No se observa nódulos de carácter sospechoso ni focos de condensación. Quiste aéreo de pared fina paracisural izquierdo. Sin lesiones óseas de carácter agresivo. Fractura por acuñamiento fusión del cuerpo vertebral D5. Deformidad de la cabeza humeral izquierda. Secuelas de fracturas costales posteriores derechas, casi a nivel de la unión costovertebral.
Impresión: Tromboembolismo pulmonar de aspecto agudo lobar inferior derecho. Dilatación de cámaras cardíacas derechas. Ateromatosis aortocoronaria. Pequeña hernia hiatal.